Tomografía computada de tórax
Descripción de hallazgos: Se logra adecuada opacificación de arteria pulmonar y sus ramas segmentarias. Se identifica pequeño defecto de llenado luminal ocupando arteria subsegmentaria del segmento anterior del lóbulo superior derecho. Arteria pulmonar a nivel de la bifurcación de calibre normal (21 mm). Cámaras cardiacas de tamaño normal, con relación VD/VI menor a 1, sin desviación septal. Grandes vasos mediastínicos de trayecto y calibre normales, con placas de ateroma calcificadas parietales. Vía venosa central subclavia derecha con su extremo distal en vena cava superior. Árbol tráqueo-bronquial principal permeable. Pulmones hipoinsuflados, sin imágenes de condensación. Se observa derrame pleural bilateral, de moderada cuantía a derecha y leve a izquierda, atelectasia pasiva de segmentos bibasales. Linfonodos pretraqueales, carinales mediastínicos de hasta 9 mm de diámetro menor. Esófago enhebrado por sonda enteral avanzada al abdomen.
Impresión: TEP subsegmentario anterior del LSD, sin signos de sobrecarga ventricular derecha. Derrame pleural moderado a derecha, leve a izquierda, con atelectasias pasivas segmentarias bibasales.